Informe de TC de tórax

Hallazgos:
Árbol traqueo-bronquial principal permeable. Múltiples focos de condensación bilaterales, de distribución periférica, con mayor compromiso de los lóbulos inferiores. Se asocian a pequeños focos de vidrio esmerilado con engrosamiento septal y apariencia en empedrado en la periferia de ambos lóbulos superiores. No se observan nódulos pulmonares sospechosos. Superficies pleurales y pericardio sin alteraciones. Corazón de tamaño normal. Grandes vasos mediastínicos de trayecto y calibre normales. Mínima ateromatosis aórtica. Adenopatías subcarinales de hasta 12 mm. Esqueleto torácico sin lesiones de aspecto agresivo.

Impresión:
Hallazgos altamente sospechosos de neumonía por COVID 19. Adenopatías mediastínicas, posiblemente reactivas.